TOMOGRAFÍA COMPUTADA DE TÓRAX
DESCRIPCIÓN DE HALLAZGOS: Arbol tráqueo bronquial permeable, de calibre normal. Vasos supraaórticos de configuración habitual. Aorta ascendente y descendente de calibre conservado. Arteria pulmonar de calibre pulmonar. Se observan algunos linfonodos calcificados en la región pre-traqueal de hasta 15 mm. y a nivel del hilio izquierdo imagen con densidad cálcica que también probablemente corresponda a linfonodo. Corazón aumentado de tamaño a expensas del ventrículo izquierdo. Pulmones bien expandidos sin imágenes sugerentes de condensaciones ni de nódulos. Granuloma calcificado en el lóbulo medio. No observo signos de derrame pleural ni neumotórax.
IMPRESIÓN DIAGNÓSTICA: Cardiomegalia.